TC de tórax

Hallazgos:
Árbol tráqueo-bronquial principal permeable. Grandes vasos mediastínicos de trayecto y calibre normal. Placas calcificadas en las paredes aorticas. Pulmones bien insuflados, sin sombras de condensación. Escasas imágenes de enfisema paraseptal y centrolobulillar. Pequeño nodulo calcificado en el lobulo inferior derecho. Nodulo de 3,4 mm en el segmento lateral del lobulo medio. Escasas imágenes de enfisema paraseptal en los lobulos superiores. No se observa derrame pleural. No se observa linfonodos mediastínicos aumentados de tamaño. Corazón de tamaño normal. Calcificaciones en arterias coronarias. Pequeña hernia diafragmática posterior izquierda con contenido adiposo.

Impresión diagnóstica:
Enfisema pulmonar leve. Pequeño nódulo pulmonar del lobulo medio, de naturaleza indeterminada. Ateromatosis calcica aortica y coronaria.